Hallazgos: Tráquea y bronquios principales permeables. Densidades con patrón reticular grueso subpleural bilateral, asociado a panalización subpleural bilateral que predomina en lóbulos superiores y bronquiectasias por tracción. Se asocian a imágenes de enfisema centroacinar y paraseptal. No se observa imágenes de condensación ni nódulos mayores de 4 mm. No se observa derrame pleural. Linfonodos discretamente aumentados de tamaño en localización paratraqueal y subcarinal, que miden 11 mm de diámetro menor respectivamente. Corazón de tamaño aumentado. Calcificación en el plano valvular aórtico. Grandes vasos mediastínicos de calibre normal. El tronco arterial braquiocefálico derecho tiene un trayecto tortuoso, lo que puede traducirse en radiografía como ensanchamiento mediastínico paratraqueal derecho. Placas de ateroma con algunas calcificaciones en la aorta. En el séptimo arco costal izquierdo se observa una lesión focal de baja densidad, asociada a áreas escleróticas. Nódulo paravertebral izquierdo de 11 mm de diámetro a nivel de T9, en relación a la raíz nerviosa de T8. Quiste del polo superior del riñón derecho, que mide 7 cms.
Impresión diagnóstica: Cambios de aspecto fibrótico pulmonares bilaterales con patrón inconsistente con UIP, posiblemente en relación a hábito tabáquico por su asociación con enfisema. Pequeña calcificación del plano valvular aórtico. No se observa masa mediastínica. Ateromatosis aórtica. Nódulo paravertebral izquierdo de naturaleza indeterminada. Se sugiere complementar con resonancia magnética de columna. Lesión focal costal izquierda inespecífica, de aspecto no agresivo.